Informe de TC de tórax
Descripción de hallazgos: Árbol tráqueo-bronquial principal permeable. Respecto a estudio previo, se constata que ha aumentado el tamaño de los nódulos pulmonares, por ej: · Apical derecho periférico, de 5 mm a 8 mm. · Dos del segmento anterior del LSD, el mayor de 5 mm. · Basal anterior derecho, de 4 a 6 mm. · Basal posterior derecho, de 12 a 14 mm. · Anterior del LSI, de 6 a 8 mm. · Lingular superior de 5 a 7 mm · Basal posterior izquierdo de 6 a 8 mm. · Basal lateral izquierdo de 5 a 7 mm Impactación mucosa de bronquio subsegmentario basal posterior derecho, sin cambios. Adenopatías paratraqueales inferiores derechas y subcarinales, de igual tamaño que en estudio previo. Adenopatías hiliares derechas, de hasta 22 mm, sin cambios. Grandes vasos mediastínicos de trayecto y calibre normales. Aorta con placas de ateroma mixtos, con superficie irregular en su porción descendente. No se observa derrame pleural. Corazón de tamaño normal. No hay derrame pericárdico. Estructura ósea sin evidencia de lesiones destructivas. Catéter venoso con extremo en la vena innominada.
Impresión: Nódulos pulmonares de mayor tamaño que en estudio anterior. Adenopatías mediastínicas e hiliares derechas sin cambios significativos.